TOMOGRAFÍA COMPUTADA DE TÓRAX
DESCRIPCIÓN DE HALLAZGOS: Examen técnicamente adecuado con correcta opacificación de la arteria pulmonar y sus ramas. No se observan defectos de lleno en el árbol arterial pulmonar. La arteria pulmonar es de calibre normal con un diámetro aproximado de 21 mm. Corazón de tamaño normal, con cámaras cardíacas cuya relación VD/VI es menor a 1. No se observa engrosamiento ni derrame pericárdico. Grandes vasos mediastínicos de trayecto y calibre conservado. No se observan adenopatías hiliares ni mediastínicas. Árbol traqueo bronquial principal permeable. No se observan focos de condensación. No se observan nódulos mayores de 5 mm. No se observan engrosamiento pleural, derrame ni neumotórax. Catéter de reservorio pectoral derecho con extremo distal ubicado en aurícula derecha. Esqueleto torácico sin evidencia lesión ósea ni traumática destructiva.
IMPRESIÓN: Examen sin evidencia de tromboembolismo pulmonar.